HALLAZGOS: Aorta torácica de trayecto y calibre normal. No se observan signos de disección, hematoma intramural ni ulcera penetrante. Leve ateromatosis cálcica de arco aórtico. Vasos supraaorticos de trayecto y calibre normales. Arteria pulmonar a nivel de la bifurcación de calibre normal. Cámaras cardiacas de tamaño normal, sin desviación de septo y con relación VD/VI menor a 1. Árbol tráqueo-bronquial principal permeable. Bronquiectasias apicales derechas asociada a áreas de relleno alveolar peribronquiales. No se identifican nódulos mayores de 4 mm. No se observa derrame pleural. No se observa linfonodos mediastínicos aumentados de tamaño. En cortes abdominals se observa hidroureteronefrosis izquierda sin identificar un factor obstructivo.
IMPRESIÓN: Bronquiectasias apicales derechas con áreas de condensación asociada. Leve atromatosis aortica. Hidroureteronefrosis izquierda.